Informe de TC de tórax

Hallazgos:
Se ha retirado el pigtail izquierdo y se ha instalado un tubo pleural a través del quinto espacio intercostal ipsilateral. Moderado-severo hidroneumotórax izquierdo, de mayor cuantía que en estudio previo, con signos de loculación, observándose al menos dos sitios de sangrado activo, uno de ellos en relación al ingreso del tubo pleural y el otro adyacente al séptimo espacio intercostal Atelectasia compresiva del lóbulo inferior ipsilateral, parcial lingular y del segmento apicoposterior del lóbulo superior izquierdo. No se observan nódulos pulmonares sospechosos. Grandes vasos mediastínicos de calibre y trayecto normales. Placas de ateroma calcificadas aortocoronarias y vasos supraaórticos. Corazón de tamaño normal. Válvula aórtica protésica. No se observa derrame pericárdico. Adenopatía de 11 mm paratraqueal superior izquierda, sin cambios. Catéter venoso epicutáneo derecho con extremo distal en unión cavo atrial. Enfisema de las partes blandas torácicas derechas. Alambres de esternotomía alineados y continuos. No se observan lesiones destructivas en esqueleto torácico. Cambios degenerativos de la columna dorsal.

Impresión diagnóstica:
Hemo-neumotórax izquierdo moderado- severo loculado, con signos de sangrado activo.